Hallazgos:
Vía aérea principal permeable. Opacidades reticulares periféricas, bronquiolectasias por tracción sin gradiente definido. No se observa panal o signos de atrapamiento aéreo. Nódulos irregulares calcificados bilaterales, algunos ramificados, de aspecto cicatricial. No se observan focos de condensación ni nódulos sospechosos. Atelectasia sub segmentaria del segmento basal lateral del lóbulo inferir izquierdo. Superficies pleurales y pericardio sin alteraciones. Grandes vasos mediastínicos de tamaño conservado. Ateromatosis aórtica y coronaria. Corazón de tamaño normal. No se observan linfonodos mayores de 10 mm en el mediastino. Hernia hiatal por deslizamiento. No se observan lesiones óseas destructivas en el esqueleto torácico.

Impresión:
Enfermedad pulmonar intersticial inicial con elementos de fibrosis, con patrón de probable UIP. Ateromatosis aórtica y coronaria. Hernia hiatal por deslizamiento.